TC de tórax
Hallazgos: Vía aérea central permeable. No se observa focos de condensación. Ha aparecido pequeña opacidad nodular en vidrio esmerilado de 11 mm en el segmento apicoposterior de lóbulo superior izquierdo (imagen 64). Nódulo sólido de 6 mm ubicado en el segmento lateral del lóbulo medio (imagen 169) y nódulo sólido de 4 mm ubicado en el segmento basal lateral del lóbulo inferior izquierdo (imagen 191), sin cambios significativos respecto estudio previo. Nódulo calcificado de 2 mm ubicado en el segmento posterior del lóbulo superior derecho (imagen 121), benigno. Superficies pleurales y pericardio sin alteraciones. Corazón de tamaño normal. Grandes vasos mediastínicos de trayecto y calibre normales. Placas de ateroma parcialmente calcificada a nivel del arco aórtico. No se observan adenopatías mediastínicas, hiliares ni axilares. Tampoco hay evidencia de lesiones óseas traumáticas ni infiltrativas. Leve espondilosis dorsal media. Lesión de estirpe lipomatosa de 47 mm en relación al músculo serrato izquierdo, sin variaciones.
Impresión: Tenue opacidad en vidrio esmerilado del lóbulo superior izquierdo inespecífica. Pequeños nódulos pulmonares bilaterales, estables. Ateromatosis aórtica.